TC de tórax

Hallazgos:
Aorta permeable y de calibre normal. No se observa signos de sangrado activo. Tronco de la arteria pulmonar permeable de calibre normal, sin trombos en sus ramas principales. Corazón de tamaño normal. Sin derrame pericárdico. Calcificaciones coronarias y en el plano valvular aórtico. Catéter venoso de inserción periférica izquierdo con extremo distal en vena innominada y otro subclavio izquierdo con extremo distal en vena cava superior. Se ha instalado un catéter venoso yugular derecho con extremo distal en aurícula derecha. No se observan adenopatías mediastínicas o hiliares. Sondas enterales con extremo distal infradiafragmático. Nódulo tiroideo derecho, sin cambios. Tráquea y bronquios principales permeables, con escasas secreciones en su tercio medio - inferior. Tubo traqueal con extremo distal en posición baja, a 18 mm de la carina. Atelectasia parcial de los lóbulos inferiores. Enfisema paraseptal bilateral leve. Pequeño nódulo sólido de 3 mm en el segmento apical del LSI (imagen 81), sin cambios. Derrame pleural bilateral leve, mayor que en examen previo. Drenaje multipropósito en el receso costofrénico lateral izquierdo. Sin lesiones óseas de carácter agresivo.

Impresión:
Sin signos de sangrado activo. Aumento del derrame pleural bilateral. El resto del estudio sin variaciones.